TC DE TÓRAX

HALLAZGOS:
Árbol traqueo bronquial principal permeable. Moderado enfisema centrolobulillar y paraseptal bilateral, asociado a finas opacidades reticulares, bronquiolectasias aisladas y vidrio esmerilado periféricos, principalmente en los lóbulos inferiores. Tres nódulos en segmento basal posterior de LID (imagen 94, 103 y 109), la mayor tamaño mide 9 mm, una lesión nodular de 7 mm en el segmento basal lateral (imagen 112) del LID, otra lesión nodular de 6 mm en el segmento anterior del LSD (imagen 60), nódulo de 6 mm en el segmento anterior del LSI (imagen 129) y una opacidad nodular de 13 mm en el segmento lateral del LII de 13 mm (Imagen 122). Otros pequeños nódulos bilaterales menores de 4 mm. Leve engrosamiento septal de los segmentos apical y anterior de LSD. No se observan imágenes de condensación. Superficies pleurales y pericardio sin alteraciones. No se observa derrame pleural. Corazón de tamaño normal. No se observan linfonodos mediastínicos mayores a 10 mm. Algunos linfonodos hiliares de hasta 7 mm, inespecíficos. Masa sólida con realce heterogéneo en el interior del canal raquídeo, que se extiende aproximadamente desde el nivel T5 a T8 nivel que protruye a través del canal foraminal formando una masa polilobulada paravertebral izquierda, que en conjunto tiene un diámetro mayor de 29 mm con algunas pequeñs áreas de erosión ósea . No se observan otras lesiones óseas traumáticas ni destructivas en el esqueleto óseo torácico.

IMPRESIÓN:
Masa sólida intrarraquídea, con extensión paravertebral izquierda de aspecto neoplásico. Nódulos pulmonares bilaterales que pueden corresponder a implantes secundarios. Enfisema pulmonar asociado a enfermedad pulmonar difusa, considerar entre los diagnósticos diferenciales neumonía descamativa.